INFORME DE TC DE TÓRAX
HALLAZGOS: Tráquea y bronquios principales permeables, de calibre normal. Prácticamente se han resuelto las áreas en vidrio esmerilado del LSD y el engrosamiento septal del LID. No han aparecido opacidades pulmonares. No se aprecian nódulos sospechosos. Ha disminuido el derrame pleural bilateral, actualmente mayor a derecha y ambos de leve cuantía. Disminución del compromiso atelectásico del LID, persistiendo la imagen basal en banda. Corazón de tamaño norma. Similar leve derrame pericárdico. Grandes vasos mediastínicos de trayecto y calibre normal. No visualizo adenopatías mediastínicas e hiliares en este estudio sin contraste. No se observan lesiones óseas de aspecto agresivo. Se mantiene el edema del tejido adiposo subcutáneo de la pared torácica.
IMPRESIÓN: Resolución de las áreas en vidrio esmerilado del LSD y del engrosamiento septal del LID. Leve derrame pleural bilateral, de menor cuantía. Leve derrame pericárdico, sin cambios. Resto del estudio sin nuevos hallazgos.